Tomografía computada de tórax
Hallazgos: Válvula aórtica tricúspide con engrosamiento y calcificaciones en los velos coronarianos. No se observa limitación significativa de la apertura valvular. Aterosclerosis aórtica con placas distribuidas en el cayado y aorta descendente, con escasas calcificaciones. Dilatación de la raiz aórtica y de la aorta ascendente, con diámetro mayor en la raiz de 48 mm. El nacimiento de las arterias coronarias es normal. Las medidas de la aorta son: Anillo valvular: 32 mm. Región sinusal: 48 mm (diámetro máximo). Unión sinotubular: 42 mm Aorta ascendente proximal: 45 mm. Aorta ascendente tercio medio: 45 mm. Cayado aortico: 29 mm. Aorta descendente: 29 mm. Corazón de tamaño normal. No hay trombos intracavitarios. Circulación pulmonar conservada. Árbol tráqueo-bronquial principal permeable. Pulmones sin imágenes de condensación ni nódulos sospechosos. No se observa derrame pleural. No se observa linfonodos mediastínicos aumentados de tamaño.
Impresión: Vavulopatía aórtica. Dilatación de la raiz aórtica y aorta ascendente.